TC de tórax

Hallazgos:
Arbol traqueo bronquial principal permeable. Pulmones hipoinsuflados. En las bases particularmente se observa un patrón en mosaico posiblemente consecuencia de cortes adquiridos en espiración. Se observan algunos nódulos pulmonares calcificados de aspecto benigno. Las estructuras vasculares mediastínicas no presentan alteraciones. En particular el tronco de la arteria pulmonar se observa de calibre normal. No se observan linfonodos mediastínicos aumentados de tamaño. El mayor de ellos mide aproximadamente 9 mm. y se ubica en situación paratraqueal inferior derecha. Cámaras cardiacas de tamaño normal. No se observa derrame pleural. No se observa derrame pericárdico. Fracturas costales a izquierda.

Impresión diagnóstica:
Nódulos pulmonares de aspecto benigno. No se observa adenopatías mediastínicas.